Informe de TC de tórax
Descripción de hallazgos: Ascenso gástrico retroesternal. Colección hidroaérea en mediastino anterior adyacente a la cámara gástrica. La esternotomía media presenta desplazamiento de los segmentos óseos en comparación con radiografía previa y signos de erosión en los bordes, lo que pudiera representar un signo de infección. Derrame pleural izquierdo de leve cuantía. Bandas atelectásicas en las bases pulmonares. Lobulación lateral de la cúpula frenica derecha ¿hernia diafragmática?